Hallazgos: Tráquea y bronquios principales permeables, con calcificaciones marginales de su pared. Pequeño divertículo traqueal posterolateral derecho. No se observa imágenes sugerentes de condensación. Ha aparecido banda atelectasica lingular. Múltiples nódulos pulmones bilaterales de pequeño tamaño de aspecto solido, los más grandes un lóbulo inferior derecho, de hasta 6 mm de ubicación subpleural y periférica, sin cambios. en el segmento superior del lóbulo inferior derecho, sin cambios respecto estudio previo. No han aparecido nuevos nódulos. Superficies pleurales y pericardio sin alteraciones. Corazón de tamaño normal. Grandes vasos mediastínicos de trayecto y calibre normal. Escasa ateromatosis aortica. No se observan adenopatías mediastínicas. Esqueleto torácico sin lesiones traumáticas ni destructivas. Cambios degenerativos de columna dorsal.
Impresión: Nódulos pulmonares bilaterales sólidos estables.